Tomografía computada de tórax
Hallazgos: Árbol traqueobronquial principal permeable. No se identifica focos de condensación ni nódulos sospechosos. Superficies pleurales lisas. No se observa derrame pleural. Corazón de tamaño normal. Grandes vasos del mediastino de calibre normal, permeables. Adenopatías paracardiacas bilaterales de hasta 10 mm en sus ejes menores. Linfonodos paratraqueales derechos y subaórticos de hasta 9 mm en los mismos ejes. Esqueleto torácico sin lesiones traumáticas ni destructivas. Bloque vertebral T3-T4.
Impresión: Adenopatías paracardíacas bilaterales.